Tomografía computada de tórax
Hallazgos: Vía aérea principal permeable. Se han hecho más evidentes algunas opacidades nodulares peribroncovasculares, algunas de ellas más sólidas y otras marginadas por un halo de vidrio esmerilado. La más conspicua se ubica en el segmento basal anterior del lóbulo inferior derecho . No se observa derrame pleural. Grandes vasos mediastínicos de calibre normal. Corazón de tamaño normal. Mínimo derrame pericárdico. No se identifican adenopatías mediastínicas. Esqueleto visible sin evidencias de lesiones traumáticas ni destructivas.
Impresión: Nódulos pulmonares bilaterales, algunos sólidos y otros subsólidos, de probable origen inflamatorio-infeccioso. Mínimo derrame pericárdico.